TC de tórax

Hallazgos:
Tráquea y bronquios principales permeables. Oclusión por material hipodenso, presuntamente tapón mucoso del bronquio del lóbulo inferior derecho, asociado a atelectasia consecutiva segmentaria. Atelectasia subsegmentarias del la língula. Nódulo de 4 mm en lóbulo inferior izquierdo (imagen 168). Superficies pleurales, pericardio sin alteraciones. Corazón de tamaño normal. Grandes vasos del mediastino de calibre en general conservado. Calcificación moderada del arco aórtico. No observo adenopatías mediastínicas.

Impresión:
Tapón mucoso bronquial en lóbulo inferior derecho. Atelectasias de predominio basal. Pequeño nódulo pulmonar de naturaleza indeterminada. Ateromatosis aórtica.